Tomografía computada de tórax

Descripción de hallazgos:
Árbol traqueo bronquial principal permeable. Engrosamiento bronquial difuso y escasas secreciones traqueales. Enfisema centrolobulillar confluente y paraseptal de predominio en lóbulos superiores, estable. Persisten estables en tamaño y número los nódulos sólidos bilaterales (p.ej. en lóbulo superior derecho imagen 79 y 94 y otro de mayor tamaño de 7 mm en base derecha). Los nódulos de morfología triangular, con aspecto de linfonodos intrapulmonares, tampoco muestran cambios. No han aparecido nuevos nódulos pulmonares. No se identifica imágenes de condensación. Disminución de la bandas atelectásicas de la língula inferior. Superficies pleurales y pericardio sin alteraciones, sin derrame. Corazón de tamaño normal. Stent en arteria CD y calcificaciones coronarias. Grandes vasos mediastínicos de trayecto y calibre normal. Leves placas cálcicas parietales en el arco aórtico. Linfonodos hiliares y mediastínicos de tamaño normal Esqueleto torácico sin lesiones traumáticas ni destructivas. Pequeña hernia hiatal por deslizamiento.

Impresión:
Control de histiocitosis de células de Langerhans, estable. Enfisema pulmonar estable. Ateromatosis aortocoronaria.